Hallazgos:
Examen técnicamente adecuado con buena opacificación del tronco de la arteria pulmonar y sus ramas. No se observan defectos de llene sugerentes de trombos. Corazón de tamaño normal, con relación VD/VI < 1. No se observa derrame pericárdico. Tronco arteria pulmonar de calibre normal, mide 27 mm. Resto de los grandes vasos mediastínicos de trayecto calibre normales. Adenopatías hiliares bilaterales de hasta 9 mm. No se observan adenopatías mediastínicas ni axilares. Sonda enteral que transcurre por el esófago torácico, con extremo distal en fondo gástrico. No se observa derrame pleural. Ascenso del hemidiafragma derecho. Vía aérea central permeable. Leve dilatación bronquial bilateral. Traqueocele de 33 mm en el eje cefalocaudal, sin signos de complicación. Extensas opacidades en vidrio esmerilado de predominio peribroncovascular, asociado a retículo subpleural y pequeñas condensaciones periféricas en ambos hemicampos pulmonares. En este contexto no se observan nódulos sospechosos. Atelectasia subsegmentaria del segmento apical del lóbulo superior derecho, con bronquiectasias por tracción. Trazas de enfisema centroacinar. Anterolistesis de T9. Cambios degenerativos de la columna dorsal baja. No se observa lesiones óseas destructivas.

Impresión diagnóstica:
Examen negativo para tromboembolismo pulmonar. Extensas opacidades en vidrio esmerilado y pequeños focos de condensación periféricos asociados a adenopatías hiliares, probablemente en contexto inflamatorio - infeccioso. Es difícil precisar si este compromiso es residual o sobreagregado a su enfermedad. Enfisema centroacinar leve.